TC de tórax

Hallazgos:
Vía aérea principal permeable. No identifico focos de condensación ni nódulos. Pequeños granulomas en el segmento basal posterior del lóbulo inferior derecho, benignos. Superficies pleurales y pericardio sin alteraciones. Corazón de tamaño normal. Grandes vasos mediastínicos de calibre y trayecto conservados. No se identifican linfonodos mediastínicos aumentados de tamaño. Esqueleto torácico sin lesiones óseas traumáticas ni destructivas evidentes. Espondilosis dorsal. Reservorio de quimioterapia yugular derecho con extremo distal en vena cava superior.

Impresión:
Estudio sin signos de metástasis de primario conocido.